Informe de TC de tórax

Hallazgos:
Aorta torácica permeable y de calibre normal, sin flap de disección ni hematomas parietales. Presenta extensa enfermedad ateromatosa predominantemente no calcificada, con placas de superficie irregular en el arco y segmento descendente. No se observa compromiso de la aorta ascendente tubular. Troncos supraaórticos permeables y de calibre conservado, arterias subclavias permeables y de calibre normal. Corazón de tamaño normal. Calcificaciones en el anillo mitral y en los velos de la válvula aórtica, así como en las arterias coronarias. No se observa derrame pericárdico. Aumento de grosor de las paredes del VI. Tronco arterial pulmonar de 31 mm, sin trombos en sus ramas principales. Linfonodos mediastínicos e hiliares de tamaño normal. No se observa derrame pleural. Nódulos hipodensos tiroideos bilaterales. Vía aérea principal permeable, con engrosamiento parietal difuso. Algunas densidades nodulares centrolobulillares en el lóbulo medio. No se observa focos de condensación ni nódulos de morfología sospechosa. Sin lesiones óseas de carácter agresivo. Calcificaciones en las partes blandas perihumerales bilaterales. La distancia mínima entre el pericardio y la tabla interna del esternón es de 9 mm, medido a nivel del cuerpo distal. Nódulo ovalado con densidad tejido adiposo en relación a los músculos de la cintura escapular derecha, posiblemente lipoma.

Impresión:
Nódulos centrolobulillares en el lóbulo medio, que puede ser de origen inflamatorio. Ateromatosis aortocoronaria, con placas de superficie vulnerable en arco aórtico y aorta descendente. Leve dilatación de la arteria pulmonar. Nódulos tiroideos.